Tomografía computada de tórax

Hallazgos:
Árbol traqueo bronquial principal permeable. Divertículo traqueal derecho de 6 mm. No se observa imágenes de condensación. Imágenes lineales en el lóbulo superior izquierdo asociado a bronquiectasias cilíndricas y signos de disminución de volumen. También se observa algunas bronquiectasias cilíndricas hacia el lóbulo inferior izquierdo. Moderado enfisema centrolobulillar y paraseptal bilateral, de predominio izquierdo. Nódulos calcificados bilaterales, benignos. No se observa nódulos sospechosos. Superficies pleurales y pericardio sin alteraciones. Corazón de tamaño normal. Grandes vasos mediastínicos de trayecto y calibre normales. No se observa linfonodos mediastínicos aumentadas de tamaño. Esqueleto torácico sin lesiones traumáticas ni destructivas.

Impresión diagnóstica:
Cambios de aspecto secuelar en el lóbulo superior izquierdo, posiblemente post TBC. Enfisema pulmonar moderado.